Tomografía computada de tórax

Hallazgos:
Cambios postquirúrgicos de toracotomía izquierda y revascularización miocárdica. Cicatrices parenquimatosas en segmento anterior del lóbulo superior izquierdo y material de sutura en la periferia del pulmón. LIMA - DA y puentes Ao a CD y Ao a Cx. Stents coronarios en territorio DA y circunfleja. Clips quirúrgicos en mediastino. Árbol traqueo-bronquial principal permeable. Ascenso del hemidiafragma izquierdo. No se identifican focos de condensación ni nódulos sospechosos. Atelectasia parcial del lóbulo superior e inferior izquierdos. Leve enfisema centroacinar no confluente. No se observa derrame pleural ni pericárdico. Corazón aumentado de tamaño. Calcificaciones coronarias. Vasos supraaórticos marcadamente elongados, con algunas placas ateromatosas calcificadas. Aorta torácica de calibre conservado, con placas calcificadas en el arco y porción descendente. Tronco la arteria pulmonar de 29 mm. No se observa linfonodos mediastínicos mayores de 10 mm. Secuelas de fracturas de arcos costales posteriores izquierdos. Dilatación del esófago con contenido líquido.

Impresión diagnóstica:
Cambios postquirúrgicos de toracotomía izquierda y revascularización miocárdica. Ascenso del hemidiafragma izquierdo, con atelectasias parciales. Leve enfisema pulmonar Cardiomegalia. Ateromatosis aortocoronaria y de vasos supraaórticos. Dilatación esofágica.